TOMOGRAFÍA COMPUTADA DE TÓRAX
HALLAZGOS: Árbol tráqueo-bronquial principal permeable. Grandes vasos mediastínicos de trayecto y calibre normal. Calcificaciones parietales aorticas. Pulmones moderadamente insuflados, con engrosamiento septal interlobulillar bilateral, predominantemente periférico y en segmentos inferiores. Nódulo mixto, en parte solido y en vidrio esmerilado en segmento apical del LSD, de 13 mm. Leve derrame pleural bilateral, mayor a izquierda. Adenopatía aortopulmonar de 13 mm de diámetro menor. Corazón levemente aumentado de tamaño. Fracturas desplazadas de arco posterior de 11°y 12° costillas izquierdas, y del 5° al 8° arcos anteriores.
IMPRESIÓN: Fracturas costales izquierdas. Nódulo pulmonar sospechoso del LSD, se sugiere controlar en 2 meses. Derrame pleural bilateral. Adenopatía mediastínica. Leve cardiomegalia. Ateromatosis aortica calcificada.